Tomografía computada de tórax

Hallazgos:
Aorta ascendente de 32 mm de diámetro y arco aórtico transverso de 25 mm de diámetro. Valores en rango normal. Dilatación fusiforme del tercio proximal de la aorta descendente que alcanza hasta 37 mm de diámetro. Ateromatosis cálcica de aorta ascendente, arco aórtico y aorta descendente. Hipertrofia ventricular izquierda. Linfonodos mediastínicos de tamaño normal. Superficies pleurales y pericardio sin alteraciones. Árbol tráqueo-bronquial principal permeable. Enfisema paraseptal y centrilobulillar de predominio en lóbulos superiores. Nódulo pulmonar de 5 mm en el segmento anterior del LSI. Espondilosis dorsal.

Impresión:
Aneurisma fusiforme de la aorta descendente. Ateromatosis cálcica de la aorta torácica. Hipertrofia ventricular izquierda. Enfisema pulmonar. Nódulo pulmonar de naturaleza indeterminada en el LSI.